TOMOGRAFÍA COMPUTADA DE TÓRAX

HALLAZGOS:
Árbol traqueobronquial principal permeable. Parénquima pulmonar adecuadamente insuflado, escasas imágenes impactación mucosa bronquial. Calcificación parenquimatosa en el segmento superior del lóbulo inferior derecho asociado ganglio calcificado en el hilio pulmonar derecho, con efecto de secuela de infección granulomatosa. Superficies pleurales, pericardio sin alteraciones. Moderada calcificación ateromatosa de la aorta y coronarias. No observo adenopatías mediastínicas. Algunas fracturas consolidadas de arcos anteriores a derecha. Lesión ósea esclerótica del 10º arco costal posterior izquierdo, aspecto sugerente de localización secundaria.

IMPRESIÓN DIAGNÓSTICA:
Lesión ósea costal con aspecto sospechoso de implante secundario. Secuela de infección granulomatosa en el pulmón derecho. Ateromatosis cálcica aórtica y coronaria.